Informe de TC de tórax
Descripción de hallazgos: Vía aérea principal permeable. Leve engrosamiento de las paredes bronquiales. No se observan imágenes de condensación. Tenues opacidades reticulares pulmonares periféricas bilaterales de predominio basal, asociada a tenue vidrio esmerilado. Patrón de atenuación en mosaico y parénquima pulmonar bilateral. Persisten algunos nódulos pulmonares bilaterales, destacando nódulos sólidos de 8 mm en segmento anterior del lóbulo superior izquierdo y de 6 mm en segmento basal posterior del lóbulo inferior izquierdo, que no han variado significativamente de tamaño respecto a examen previo. No se observa derrame pleural ni neumotórax. Aumento de calibre de la aorta ascendente, mide 40 mm. extensas placas de ateroma calcificadas parietales aórticas y de tronco supraaórticos. Tronco de la arteria pulmonar de calibre normal. Corazón de tamaño normal, con calcificaciones en arterias coronarias, en anillo mitral y plano valvular aórtico. Linfonodos mediastínicos de tamaño normal.
Impresión: Nódulos pulmonares bilaterales, de naturaleza indeterminada, estables en tamaño. Enfermedad pulmonar difusa. Considerar dentro de los diagnósticos diferenciales neumonitis por hipersensibilidad, se ha mantenido estable. Ateromatosis cálcica aórtica, tronco supraaórticos y de arterias coronarias. Dilatación de aorta ascendente, signos de estenosis valvular aortica.